Hallazgos: Pequeños nódulos pulmonares bilaterales, sin cambios. El árbol tráqueo bronquial principal se observa permeable. Pulmones sin condensaciones. No se observa linfonodos mediastínicos aumentados de tamaño. No se observa derrame pleural. Cámara cardiaca de tamaño normal. Las estructuras vasculares mediastínicas no presentan alteraciones.
Impresión: Pequeños nódulos pulmonares bilaterales, estables respeto a exámenes previos..